Tomografía computada de tórax
Hallazgos: Aorta torácica de calibre y trayecto normal. No se observa imágenes de disección o hematoma intramural. No se observa placas ateromatosas. Las ramas del arco aórtico no presentan alteraciones. Insuflación pulmonar adecuada. No se observan focos de condensación. No se observa derrame pleural. Árbol traqueo bronquial principal permeable. No se observa linfonodos mediastínicos aumentados de tamaño.